TC de tórax

Hallazgos:
trombosis venosa mesentérica. HALLAZGOS: Bandas atelectásicas en ambos lóbulos inferiores mayor a derecha por ascenso diafragmático. Nódulo calcificado de 3 mm de diámetro en el segmento apical del lóbulo superior derecho, de aspecto benigno. El árbol tráqueo bronquial principal se observa permeable. Las estructuras vasculares mediastínicas se observan de calibre normal. Calcificaciones parietales aórticas escasas. Calcificaciones en arterias coronarias. Ascitis. Signos de daño hepático crónico.